Descripción de hallazgos:
Árbol traqueo-bronquial principal permeable. Leve engrosamiento de las paredes bronquiales y escasas secreciones traqueales. No se observan focos de condensación ni nódulos sospechosos. Bandas atelectásicas bibasales. Superficies pleurales y pericardio sin alteraciones. Corazón de tamaño normal. Grandes vasos mediastínicos de trayecto y calibre normales. Tenues calcificaciones parietales en la aorta No se observan linfonodos mediastínicos aumentados de tamaño. Clips quirúrgicos en relación a la mama izquierda. Tiroides levemente aumentada de tamaño. Esqueleto torácico sin lesiones.

Impresión:
Mínima ateromatosis aórtica. Bocio difuso leve.